Tomografía computada de tórax

Hallazgos:
Pulmones adecuadamente insuflados. Nódulo paracisural de 2 mm en el segmento basal anteromedial del lobulo inferior izquierdo. No se observan imágenes de condensación. Contornos hiliares y mediastínicos sin alteraciones. No se observa derrame pleural ni neumotórax. Silueta cardiaca de tamaño normal.